TC DE TÓRAX
DESCRIPCIÓN DE HALLAZGOS: Tráquea y bronquios permeables, de calibre normal. Densidad reticular axial, en segmento anterior del LSI y en segmentos superiores de lóbulos inferiores, asociado a bronquiectasias por tracción. Grandes vasos de calibre conservado. La arteria pulmonar mide 25 mm, la aorta ascendente 30 mm y la descendente 21 mm. Arteria vertebral izquierda con origen en aorta. Corazón de tamaño normal. Escasa cantidad de líquido en región prevascular. No se observan linfonodos mediastínicos, hiliares ni parietales aumentados de tamaño. En región prevascular persiste lesión bien definida, de densidad de partes blandas, de 24 x 30 mm, sin variaciones respecto a examen anterior. Pleura y pericardio sin alteraciones. Estructura ósea sin alteraciones.
IMPRESIÓN DIAGNÓSTICA: Remanente post operatorio en mediastino anterior, sin cambios respecto a estudio previo. Signos de fibrosis en regiones mediales de ambos pulmones, compatible con secuelas actínicas.